TC de tórax
Hallazgos: Aorta torácica de calibre y trayecto conservados en todos sus segmentos. Prótesis valvulares mitral y aórtica, sin signos sugerentes de complicación. Electrodos epicárdicos. Medidas de la aorta: Segmento Medida (mm) Anillo valvular aórtico 25 Porción sinusal 32 Unión sino-tubular 26 Aorta ascendente proximal 31 Aorta ascendente distal 26 Arco aórtico transverso 24 Arco aórtico distal 23 Istmo 22 Aorta descendente 21 Tronco de la arteria pulmonar mide 21 mm de diámetro. Corazón de tamaño normal. Placas de ateroma calcificadas aortocoronarias, con stent en la ADA. Linfonodos mediastínicos de tamaño normal. Superficies pleurales y pericardio sin alteraciones. Árbol traqueo-bronquial principal permeable. Pulmones sin imágenes de condensación. Atelectasia subsegmentaria basal anteromedial del LII. En particular, no se identifica el nódulo pulmonar del segmento ápico-posterior del LSI descrito en examen previo. Ha aparecido un nódulo menor de 4 mm en el LSI (imagen 48), no visible en estudio previo. Alambres de esternorrafia en línea media, sin interrupciones. Resto del esqueleto torácico sin lesiones.
Impresión: Aorta torácica de calibre normal. Ateromatosis aortocoronaria con stent en la ADA. Pequeño nódulo pulmonar izquierdo de naturaleza indeterminada.